TOMOGRAFÍA COMPUTADA DE TÓRAX
HALLAZGOS: Raíz y aorta torácica de calibre normal en todos sus segmentos, sin alteraciones parietales significativas. No se identifican imágenes sugerentes de hematomas intramurales ni flaps de disección. No se observan arterias bronquiales dilatadas. Normal origen de los vasos coronarios. Troncos supraaórticos permeables y de origen habitual. Tronco de la arteria pulmonar y ramas principales permeables y de calibre normal, sin defectos de llene en el árbol arterial pulmonar compatibles con trombos. Tronco de la arteria pulmonar de 24 mm. Cámaras cardiacas de tamaño conservado. No se observan linfonodos mediastínicos ni hiliares aumentados de tamaño. Superficies pleurales y pericardio sin alteraciones. Árbol traqueo-bronquial principal permeable. No se observan focos condensación ni nódulos pulmonares sospechosos. Discreto retículo subpleural posterior bilateral, posiblemente por hipoventilación. No se observan lesiones de carácter agresivo en el esqueleto torácico.
IMPRESIÓN: Estudio de vasos pulmonares sin hallazgos patológicos significativos.